Informe de TC de tórax
Hallazgos: Traquea y bronquios permeables, de calibre conservado. Parénquima pulmonar de estructura normal, sin foco de condensación. Pequeño nódulo en el lóbulo medio sin cambios al comparar con estudio anterior. No se observa derrame pleural. Grandes vasos mediastínicos de trayecto conservado. Leve dilatación de la raíz aórtica, mide 41 mm en la región sinusal. Placas de calcio en la pared aórtica. Corazón de tamaño normal. Pericardio sin alteraciones. Linfonodos hiliares y mediastínicos de tamaño normal. No se observan lesiones óseas destructivas.
Impresión diagnóstica: Pequeño nódulo pulmonar en el lóbulo medio sin cambios al comparar con estudio previo.